Descripción de hallazgos: Tráquea y bronquios principales de calibre normal, permeables. No se identifican nódulos pulmonares sospechosos ni imágenes de condensación. Superficie pleural y pericardio sin alteraciones. Corazón de tamaño normal. Grandes vasos mediastínicos de calibre y trayecto normales. No se observa adenopatías mediastínicas ni axilares. En particular no se identifican signos de neumomediastino ni colecciones periesofágicas. Esófago no dilatado. Esqueleto torácico sin lesiones de aspecto infiltrativo ni destructivo evidentes.
Impresión: Examen sin hallazgos de significado patológico.